TC de tórax

Hallazgos:
Ascenso del hemidiafragma izquierdo, posiblemente por frenoparálisis. Árbol tráqueo-bronquial principal permeable, con leve engrosamiento de las paredes bronquiales. Pulmones sin imágenes de condensación. Atelectasia parcial de segmentos basales izquierdos. Granuloma calcificado en el lóbulo superior derecho. Pequeño nódulo subpleural de 2 mm en el segmento superior del LID (imagen 156). Pericardio sin alteraciones. No se observa derrame pleural. Corazón de tamaño normal, levemente desplazado hacia la derecha. Aorta algo elongada y de calibre normal. Resto de los grandes vasos mediastínicos de calibre y trayecto conservados. Ateromatosis calcificada aórtica y de troncos supra aórticos. No se observa linfonodos mediastínicos aumentados de tamaño. Esqueleto torácico sin lesiones destructivas ni infiltrativas evidentes. Pequeño hemangioma del cuerpo vertebral T2. Signos de tiroidectomía.

Impresión diagnóstica:
Ascenso del hemidiafragma izquierdo, con mayor probabilidad secundario a una parálisis frénica. Atelectasia basal izquierda secundaria. Ateromatosis aórtica y de troncos supraaórticos.